Hallazgos: Árbol traqueo-bronquial principal permeable. No se observan focos de condensación. Pequeños nódulos pulmonares periféricos menores de 3 mm en el lóbulo superior derecho y segmento basal lateral del LID, inespecíficos y sin cambios. Superficies pleurales y pericardicas sin alteraciones. No se observa derrame pleural. Grandes vasos mediastínicos de calibre conservado. Placas de ateroma calcificadas aórticas, en troncos supraaórticos y arterias coronarias. Corazón de tamaño normal. No se observa linfonodos mediastínicos de tamaño aumentado. Bocio, con tiroides heterogénea y con un nódulo hipodenso en el istmo de 10 mm, sin cambios. Calcificación en el LD, también sin cambios. Esqueleto torácico sin lesiones destructivas. Lesión de la cola del páncreas, de aspecto quístico y contornos lobulados, mide 37 mm de diámetro mayor, sin cambios significativos. Marcapaso subcutáneo pectoral izquierdo con electrodos con extremos en aurícula y ventrículo derechos.
Impresión: Examen sin cambios significativos respecto a estudio previo.